TC de tórax
Hallazgos: Árbol tráqueo-bronquial principal permeable. Engrosamiento difuso de la pared bronquial. Han disminuido en número y tamaño las áreas de atenuación en vidrio esmerilado parcheadas periféricas, de predominio en los segmentos anteriores de los lóbulos superiores. Persiste tenue patrón de atenuación en mosaico bilateral. Quistes enfisematosos en el lóbulo medio y en el segmento anterior del lóbulo superior izquierdo, sin cambios. Leve engrosamiento septal liso hacia lóbulos inferiores, de similar cuantía respecto a estudio previo. Atelectasia parcial del segmento posterior del lóbulo superior derecho y atelectasias subsegmentarias bibasales. Superficies pleurales sin alteraciones. Derrame pericárdico de menor cuantía. Corazón de tamaño normal. Calcificaciones coronarias. Grandes vasos mediastínicos de calibre y trayecto normales, permeables. No se identifica linfonodos mediastínicos aumentados de tamaño. Adenopatías cervicales inferiores izquierdas de hasta 18 mm, sin cambios significativos. Aumento de tamaño heterogénea del lóbulo tiroideo izquierdo. Fractura con signos de consolidación en evolución del 11o arco costal izquierdo. Ascitis moderada a severa. Nódulo suprarrenal derecho y esplenomegalia sin cambios.
Impresión: Disminución del número y tamaño de las áreas de atenuación en vidrio esmerilado, de aspecto inflamatorio-infeccioso. Leve derrame pericárdico, de menor cuantía. Resto del examen sin cambios significativos.